Informe de TC de tórax

Hallazgos:
Árbol traqueo-bronquial principal permeable. No se observa focos de condensación. Han aumentado el número y tamaño de los nódulos pulmonares bilaterales, presentan distribución al azar. El nódulo del segmento anterior del lóbulo superior derecho mide 7 mm, previamente 3 mm (imagen 172) y a modo de ejemplo algunos de los nuevos nódulos en el LSD de hasta 5 mm (imágenes 102, 76, 93, 95, 98, 103) en el LM de hasta 6 mm (imagen 148, 183), en el LSI de hasta 4 mm (imágenes 83, 108, 109, 116, 127, 161). No se identifica los pequeños nódulos centrolobulillares del lóbulo superior izquierdo, vistos en estudio previo. Enfisema paraseptal leve, sin cambios. Sutura y banda retracción de aspecto residual en el lóbulo superior derecho, sin cambios. Superficies pleurales y pericardio sin alteraciones. Corazón de tamaño normal. Grandes vasos mediastínicos de calibre y trayecto habituales. No se observa linfonodos mediastínicos aumentados de tamaño. Esqueleto torácico sin lesiones infiltrativas. Pequeña hernia hiatal por deslizamiento y hernia diafragmática posterior izquierda, sin cambios.

Impresión:
Aumento de tamaño y especialmente del número de los nódulos pulmonares bilaterales, compatibles con implantes secundarios. Resto sin variaciones.